Descripción de hallazgos: Examen técnicamente adecuado, con buena opacificación de la arteria pulmonar y sus ramas. No se observan defectos de llene en el árbol arterial pulmonar compatibles con trombos. Tronco de la arteria pulmonar de 25 mm de diámetro. Cámaras cardiacas de tamaño conservado, con relación VD/VI < 1. No se observa derrame pericárdico significativos. Grandes vasos mediastínicos sin alteraciones. No se observan linfonodos mediastínicos aumentados de tamaño. Superficies pleurales sin alteraciones. Árbol traqueo-bronquial principal permeable. Focos de condensación y vidrio esmerilado parcheadas, de distribución periférica y peribroncovascular, que compromete en todo en lóbulos, asociado a retículo intralobulillar en algunas segmentos, con apariencia “ en empedrado” y a signo del halo reverso. Bandas subpleurales en segmentos basales de lóbulos inferiores. Espondilosis dorsal.
Impresión: Examen sin evidencias de tromboembolismo pulmonar. Hallazgos compatibles con patrón típico de neumonía por COVID- 19.